Informe de TC de tórax

Descripción de hallazgos:
Examen técnicamente adecuado, con buena opacificación de la arteria pulmonar y sus ramas. No se observan defectos de llene en el árbol arterial pulmonar compatibles con trombos. Tronco de la arteria pulmonar de 28 mm de diámetro. Corazón aumentado de tamaño, con relación VD/VI < 1. Aorta torácica de calibre normal, sin evidencia de disección, úlcera penetrante ni hematoma mural. Grandes vasos mediastínicos sin alteraciones. Normal nacimiento de los troncos arteriales supraaórticos. Porciones visibles de los troncos arteriales supraaórticos de trayecto y calibre normales. No se observan linfonodos mediastínicos aumentados de tamaño. Superficies pleurales sin alteraciones. Leve derrame pericárdico. Árbol traqueo-bronquial principal permeable. Discretas atelectasias bibasales subsegmentarias. No se identifican imágenes de condensación ni nódulos mayores de 4 mm. Esqueleto torácico sin lesiones.

Impresión:
Examen negativo para tromboembolismo pulmonar y síndrome aórtico agudo. Leve derrame pericárdico.